Informe de TC de tórax
Hallazgos: Árbol tráqueo-bronquial principal permeable. Pequeño nódulo traqueal anterior que persiste post tos. Pulmones bien insuflados, sin imágenes de condensación ni nódulos mayores a 4 mm. Patrón en mosaico parcheado y bilateral con atrapamiento aéreo, asociado a menor representación del número de vasos. Atelectasia subsegmentaria basal derecha. Grandes vasos mediastínicos de trayecto y calibre normal. Derrame pleural laminar derecho. No se observa linfonodos mediastínicos aumentados de tamaño. Linfonodos submandibulares de hasta 9 mm de diámetro menor. Corazón de tamaño normal. No se visualiza glándula tiroides. Escaso tejido hiperdenso en mediastino anterior sugerente de hiperplasia tímica. Esqueleto óseo sin lesiones de aspecto destructivas ni infiltrativas.
Impresión: Control de cáncer de tiroides sin evidencia de compromiso pulmonar secundario. Patrón en mosaico con atrapamiento aéreo bilateral compatible con enfermedad de la vía aérea pequeña (bronquiolitis constrictiva). Pequeño nódulo traqueal anterior inespecífico, puede corresponder a secreción.